TC DE TÓRAX
DESCRIPCIÓN DE HALLAZGOS: Artefacto de movimiento. Vía aérea principal permeable. Ascenso del hemidiafragma derecho. Focos de condensación que comprometen parcialmente el segmento posterior del lóbulo superior derecho, los segmentos apicoposterior y anterior del lóbulo superior izquierdo y principalmente los segmentos basales de los lóbulos inferiores. Enfisema paraseptal y centrolobulillar bilateral. Derrame pleural laminar a izquierda. No se observa neumotórax. Grandes vasos mediastínicos de calibre conservado, con extensas placas de ateroma parietales aórticas y en tronco supraaórticos. Corazón de tamaño conservado. Calcificaciones en arterias coronarias. Linfonodos mediastínicos de tamaño normal, algunos de ellos parcialmente calcificados. Esófago dilatado, con contenido de retención y sonda enteral con extremo avanzado a abdomen. Catéter venoso subclavio izquierdo con extremo en tronco venoso braquiocefálico derecho. Posición escoliótica de columna dorsal de convexidad derecha.
IMPRESIÓN DIAGNÓSTICA: Focos de condensación bilaterales compatibles con neumonia multifocal. Enfisema pulmonar. Derrame pleural laminar izquierdo. Ateromatosis cálcica aórtica y de arterias coronarias.